Informe de TC de tórax
Hallazgos: Tráquea y bronquios principales permeables, de calibre normal. Muy extenso compromiso pulmonar prácticamente difuso con focos en vidrio esmerilado y áreas de relleno alveolar bilaterales, de mayor densidad a izquierda. No se observa derrame pleural ni neumotórax. No se observa linfonodos mediastínicos mayores de 10 mm. Corazón de tamaño normal. Sin derrame pericárdico. Grandes vasos mediastínicos de trayecto y calibre normal. Placas parietales calcificadas en aorta y vasos coronarios. Esqueleto torácico sin lesiones infiltrativas ni traumáticas evidentes. Cambios degenerativos de columna dorso-lumbar. Pequeña hernia hiatal.
Impresión: Muy extensa neumonía multifocal, con patrón típico de covid 19 . Ateromatosis aortocoronaria. Hernia hiatal.